TC de tórax

Descripción de hallazgos:
Arbol tráqueo bronquial principal permeable. Grandes vasos mediastínicos sin alteraciones, salvo pequeña placa calcificada en el tronco arterial braquio cefálico derecho. No se observa linfonodos mediastínicos aumentados de tamaño. Insuflación pulmonar adecuada. No se observa foco de condensación. No se observa nódulos pulmonares. Cámaras cardíacas de tamaño normal. No se observa derrame pleural.

Impresión:
Examen sin hallazgos patológicos significativos.